INFORME DE TC DE TÓRAX

HALLAZGOS:
Tubo endotraqueal a nivel de la carina. Árbol tráqueo-bronquial principal permeable con algunas secreciones adyacentes al tubo endotraqueal. Foco de condensación en los segmentos superior y basal posterior del LID. Bronquectasias quísticas bilaterales, mayor a derecha, donde predominan en lóbulo inferior y segmento apical y posterior del Lóbulo superior. Grandes vasos mediastínicos de trayecto y calibre normal. Como variante anatómica la arteria vertebral izquierda nace del arco aórtico. Linfonodos paratraqueales inferiores derechos prominentes, aunque en rango de tamaño normal. Adenopatías hiliares derechas. No se observa derrame pleural. Corazón de tamaño normal. En las porciones visibles del abdomen se aprecian algunas adenopatías en el ligamento gastrohepático.

IMPRESIÓN DIAGNÓSTICA:
Foco de condensación en el lóbulo inferior derecho. Adenopatías hiliares derechas. Bronquectasias quísticas mayor a derecha. Adenopatías en el ligamento gastrohepático.